Informe de TC de tórax
Descripción de hallazgos: Traqueostomía bien posicionada. Derrame bilateral de predominio a derecha. Atelectasia bilateral pasiva de lóbulos inferiores asociada al derrame. Se ha resuelto neumotórax visualizado en TC previa. Derrame pericárdico de moderada cuantía. Corazón de tamaño normal. Grandes vasos mediastínicos de calibre normal. El tronco de la arteria pulmonar mide 28 mm. y la aorta ascendente mide 35mm. Arteria subclavia derecha de trayecto elongado. No se observan linfonodos mediastínicos mayores a 10 mm. Fractura del arco anterior de la 3ª-4ª-5ª-6ª costillas izquierdas. Fractura del arco anterior de la 4ª y 5ª costilla derechas. Fractura de cartílago costal de la 4ª costilla derecha.
Impresión diagnóstica: Atelectasia y derrame pleural bilateral. Traqueostomía Fracturas costales bilaterales.